Informe de TC de tórax

Descripción de hallazgos:
Se obtuvo adecuada opacificación de arteria pulmonar y ramas segmentarias y subsegmentarias. No se observan defectos de llene endoluminales en las arterias pulmonares. Dilatacion del tronco de la arteria pulmonar (34 mm) La relación ventrículo derecho / ventrículo izquierdo es menor a 1. Tráquea y bronquios principales permeables, de calibre y trayecto conservado. Ateromatosis cálcica en la aorta ascendente, aorta descendente, tronco braquiocefálico, carótida común derecha, carótida común izquierda y arteria subclavia izquierda. La aorta ascendente mide 40 mm, la aorta descendente mide 36 mm. Areas de enfisema paraseptal y centrolobulillar, bilateral, mayor hacia las bases. Opacidades en vidrio esmerilado bibasales, asociado a un pequeño foco de condensación en el segmento anterior del lóbulo inferior izquierdo. Además, se observan algunas imágenes nodulares centrolobulillares, algunas de ellas con configuración de árbol en brote a nivel del segmento medial del lóbulo medio y segmento anterior del lóbulo superior derecho. Corazón de tamaño normal. Marcapaso ubicado en región subcutánea, anterior a músculo pectoral mayor izquierdo, con electrodos en ventrículo izquierdo. En relación al trayecto del electrodo, en el segmento anterior del lóbulo superior izquierdo, se observa un pequeño foco de condensación atelectásica.

Impresión diagnóstica:
Examen negativo para tromboembolismo pulmonar actual. Enfisema paraseptal y centrolobulillar bilateral, mayor a derecha. Hallazgos compatibles con enfermedad pulmonar asociada a tabaco. Las densidades centrolobulillares en arbol en brote sugieren bronquiolitis infecciosa intercurrente. Dilatacion del tronco de la arteria pulmonar ¿hipertension pulmonar? Ateromatosis cálcica de aorta y ramas principales cervicales.